Descripción de hallazgos:
Tráquea y bronquios principales permeables. Grandes vasos mediastínicos de trayecto y calibre normales. No se observa linfonodos mediastínicos aumentados de tamaño. Imágenes aisladas de enfisema paraseptal. Densidades irregulares. Residual en el vértice ambos lóbulos superiores. Pequeños nódulos pulmonares bilaterales de aproximadamente 4 m de diámetro de aspecto inespecífico: lóbulo superior derecho (imagen 67), lóbulo medio (imagen 93, 101), lóbulo inferior derecho (imagen 92, 109), lóbulo inferior izquierdo (imagen 106). No se observa derrame pleural. Pequeña imagen más en el cuerpo vertebral dorsal D7.

Impresión:
Pequeños nódulos pulmonares de naturaleza indeterminada. Enfisema leve.